Hallazgos: Árbol traqueobronquial permeable. Pulmones adecuadamente insuflados, sin imágenes de condensación ni nódulos sospechosos. Engrosamiento reticular periférico y subpleural de predominio en los lóbulos inferiores, asociado a opacidades en vidrio esmerilado. Enfisema centrolobulillar leve. Superficies pleurales y pericardio sin alteraciones. Grandes vasos mediastínicos de calibre conservado. Ateromatosis aórtica. Corazón de tamaño normal. No se observan linfonodos mediastínicos aumentados de tamaño. Adenopatía hiliar bilateral de hasta 7 mm, inespecíficas. Engrosamiento difuso de la pared esófago, leve. No se observan lesiones óseas destructivas en el esqueleto torácico.
Impresión diagnóstica: Alteración pulmonar intersticial con elementos de bronquiolitis respiratoria con fibrosis y neumonía descamativa, asociado a discreto enfisema, corresponden a patologías en espectro del daño pulmonar por hábito tabáquico. Ateromatosis aórtica. Signos sugerentes de esofagitis, se sugiere estudio dirigido con endoscopia.